Informe de TC de tórax

Antecedentes clínicos:
Shock séptico foco pulmonar, diabetes, fibrilación auricular.

Hallazgos:
Tráquea y bronquios fuentes permeables. Tubo traqueal a 35 mm de la carina. Extensas bronquiectasias quísticas y varicosas bilaterales, de predominio en los lóbulos superiores, los que se encuentran completamente atelectásicos. No se observa focos de condensación delimitados. Opacidades en vidrio esmerilado y engrosamiento septal liso en los lóbulos inferiores, mayor a derecha. Leve derrame pleural bilateral. No se observa neumotórax. Grandes vasos mediastínicos de calibre conservado. Calcificaciones parietales aórticas. Corazón aumentado de tamaño a expensas de las aurículas, los ventrículos tienen cierta morfología tubular. No se observa derrame pericárdico. Gruesas calcificaciones en casi la totalidad del pericardio. Calcificaciones coronarias. Catéter yugular derecho con extremo distal en aurícula derecha. Linfonodos mediastínicos prevasculares, paraaórticos, subaórticos, paratraqueales superiores e inferiores bilaterales y cervicales inferiores aumentados de tamaño hasta 12 mm. Leve a moderada cantidad de líquido libre peritoneal. Nódulo hipodenso cortical renal derecho de 14 mm. Esqueleto torácico sin lesiones infiltrativas.

Impresión diagnóstica:
Extensas bronquiectasias bilaterales y atelectasias cicatriciales de los lóbulos superiores. Leve derrame pleural bilateral. Signos de congestión pulmonar. Adenopatías mediastínicas. Signos tomográficos de pericarditis constrictiva. Ateromatosis aortocoronaria. Ascitis moderada.